Informe de TC de tórax

Hallazgos:
Vía aérea principal permeable. No se observa focos de condensación ni nódulos pulmonares mayores de 5 mm. Pequeño nódulo calcificado de 3 mm en el lóbulo inferior derecho, benigno. Superficie pleural lisa, sin derrame. Grandes vasos mediastínicos permeables y de calibre conservado. Catéter central con extremo distal en vena cava superior. Leve dilatación de aurícula izquierda, no se observa derrame pericárdico. Muy pequeña hernia hiatal por deslizamiento. No se observa adenopatías. Esqueleto torácico sin lesiones infiltrativas.

Impresión:
Sin evidencias de diseminación secundaria. Dilatación de aurícula izquierda.